INFORME DE TC DE TÓRAX

DESCRIPCIÓN DE HALLAZGOS:
Árbol traqueo-bronquial principal permeable. Atelectasias basales derechas y subsegmentarias izquierdas. No se observa imágenes de condensación ni nódulos. Ha desaparecido el nódulo previamente descrito en la língula. Derrame pleural bilateral, leve a derecha y laminar a izquierda. Pericardio sin alteraciones. Corazón de tamaño normal. Calcificaciones coronarias. Grandes vasos mediastínicos de trayecto y calibre normales. Pequeñas placas calcificadas en el arco aórtico. No se observan linfonodos mediastínicos aumentados de tamaño. Esqueleto torácico sin lesiones traumáticas ni infiltrativas evidentes. Pequeños nódulos hipodensos tiroideos bilaterales.

IMPRESIÓN:
Derrame pleural bilateral leve a derecha y laminar a izquierda. Pequeñas placas calcificadas en el arco aórtico y arterias coronarias.